Tomografía computada de tórax

Hallazgos:
Se obtuvo adecuada representación de los grandes vasos mediastínicos, observando aorta torácica de calibre normal con ateroma calcificado del arco y segmento descendente, sin alteraciones de su calibre. Los troncos supraaórticos presentan secuencia origen convencional, son permeables, en las distintas ramas no hay evidencias de sangrado activo en este examen. Arteria pulmonar de calibre normal. Corazón aumentado de tamaño, significativo crecimiento de ambas aurículas. Derrame pleural de leve cuantía bilateral. No hay derrame pericárdico. No se demostró adenopatías mediastínicas. Tubo traqueal bien posicionado, sonda enteral por esófago torácico con extremo distal ubicado en antro gástrico. En relación a la mama izquierda se observa voluminoso hematoma, que tiene diámetros aproximados de 18 x 15 x 16 cm, de volumen de al menos 1500 cc, presentando contenido hemático con nivel hematocrito, en relación a dicha colección hemática se observan signos de sangrado activo durante la fase tardía del estudio, sin identificar sangrado arterial puntual en fase arterial. Existe infiltración de el plano subcutáneo, glandular y musculares adyacentes al hematoma residual descrito, por contenido hemático. Pulmones parcialmente insuflados, presentando atelectasia pasiva con bronquios permeables del lóbulo inferior izquierdo. Tráquea y bronquios a izquierda permeables, oclusión con material de baja densidad del bronquio del lóbulo inferior derecho, con atelectasia hacia distal. No se demostró lesiones óseas traumáticas.

Impresión:
Voluminoso hematoma de la mama izquierda, con infiltración de los planos musculares y tejido subcutáneo adyacente, y evidencia de sangrado activo, probablemente se trata de sangrado multifocal. Ateromatosis cálcica aórtica y coronaria. Oclusión del bronquio del lóbulo inferior derecho, posiblemente por tapón mucoso. Derrame pleural bilateral.